TC de tórax

Descripción de hallazgos:
Dilatación aneurismática de la aorta ascendente proximal, de morfología fusiforme, mide hasta 49 mm de diámetro y 46 mm de longitud aproximadamente. El resto de la aorta torácica es de calibre y trayecto conservado en todos sus segmentos. Leve ateromatosis aórtica con una placa levemente irregular y de 5 mm de grosor en el cayado. Medidas de la aorta: Segmento Medida (mm) Anillo valvular aórtico 27 Porción sinusal 34 Unión sino-tubular 30 Aorta ascendente proximal 49 Aorta ascendente distal 32 Arco aórtico transverso 26 Arco aórtico distal 26 Istmo 25 Aorta descendente 29 Aorta infradiafragmática 21 Aorta a la altura del tronco celíaco 22 Aorta a la altura de la arteria mesentérica superior 20 Aorta a la altura de las arterias renales 18 Aorta infrarrenal 17 Tronco de la arteria pulmonar de 21 mm de diámetro. Corazón de tamaño normal. Linfonodos mediastínicos de tamaño normal. Superficies pleurales y pericardio sin alteraciones. Árbol traqueo-bronquial principal permeable. Pulmones adecuadamente insuflados, sin imágenes de condensación. Bandas parenquimatosas asociadas a bronquiectasias por tracción en los segmentos apicales, LM y segmento basal posterior y lateral del LII, de aspecto cicatricial. Esqueleto torácico sin lesiones. Lesión de estirpe lipomatosa en el espesor del músculo dorsal ancho izquierdo, sin variaciones significativas respecto al estudio previo.

Impresión:
Aneurisma de la aorta ascendente que compromete la región tubular, sin signos de complicación actual ni cambios significativos respecto a estudio previo.